Descripción de hallazgos:
Árbol tráqueo-bronquial principal permeable. Pulmones bien insuflados, sin imágenes de condensación. Nodulo solido de 6 mm en el segmento apical del lóbulo superior derecho (imagen 26) Nódulo sólido de 5 mm en el segmento anterior del lóbulo superior derecho (imagen 57) Nódulo sólido de 4 mm en el segmento lingular superior (imagen 74). Nódulo sólido de 4 mm paracisural en el segmento anterior del lóbulo superior derecho (imagen 75). Nodulo solido de 3 mm en el segmento superior del lóbulo inferior derecho (imagen 85). Nodulo solido de 4 mm en el segmento medial del lóbulo medio (imagen 93). Nódulo sólido de 5 mm en segmento basal lateral del lóbulo inferior izquierdo (imagen 106). Estos nodulos no presentan cambios significativos con respecto a examen previo. Nódulo sólido de 4 mm en el segmento basal anteromedial del lóbulo inferior izquierdo (imagen 100), no visualizable en etsudios previos. Pequeños nódulos pulmonares calcificados de aspecto benigno. Enfisema centroacinar en lóbulos superiores. Atelectasias en segmentos basales posteriores de ambos lóbulos inferiores. No se observa derrame pleural. No se observa linfonodos mediastínicos aumentados de tamaño. Algunos linfonodos paratraqueales inferiores y subcarinales calcificados. Grandes vasos mediastínicos de trayecto y calibre normal. Placas de ateroma parietales aórticas y en la arteria subclavia izquierda, algunas calcificadas. Corazón de tamaño normal.

Impresión diagnóstica:
Nódulos pulmonares de naturaleza indeterminada, estables en tamaño, salvo que no era visible en estudio previo. Enfisema leve en lóbulos superiores. Ateromatosis aórtica y de los vasos arteriales supraaórticos.